Descripción de hallazgos: Engrosamiento bronquial leve. Abundantes secreciones endobronquiales en las ramas del bronquio fuente izquierdo hacia los lóbulos inferior y superior. Atelectasia completa del lóbulo inferior izquierdo, parcial de la língula y bandas atelectásicas del lóbulo medio y del lóbulo inferior derecho. Leve derrame pleural izquierdo. No se observan focos de condensación ni nódulos pulmonares sospechosos. Corazón aumentado de tamaño a expensas de cavidades derechas y aurícula izquierda. Calcificaciones coronarias. Tronco de la arteria pulmonar mide 27 mm. Dilatación fusiforme de las arterias pulmonares derecha e izquierda de hasta 34 mm y 32 mm, respectivamente. Aorta torácica de calibre normal, con placas de ateroma calcificadas y no calcificadas, que se extienden a vasos supraaórticos. Defecto de llenado excéntrico de la vena yugular interna derecha. Linfonodos subcarinales calcificados. No se observan linfonodos mayores de 10 mm. Esqueleto tóracico sin lesiones destructivas. Retrolistesis C4-C5 y C5-C6. Artrosis glenohumeral bilateral. Costilla cervical izquierda. Nódulos mamarios calcificados bilaterales.
Impresión: Atelectasia completa del LII y parcial del LSI asociadas a abundantes secreciones endobronquiales. Leve derrame pleural izquierdo. Cardiomegalia. Dilatación de las arterias pulmonares derecha e izquierda. Ateromatosis aortocoronaria y de vasos supraaórticos. Trombo lineal en la vena yugular interna derecha